Informe de TC de tórax

Descripción de hallazgos:
Árbol traqueo-bronquial principal permeable, con disminución del diámetro transversal respecto al sagital de la tráquea intratorácica, con morfología "en vaina de sable", sin estenosis significativas. Enfermedad pulmonar difusa caracterizada por retículo intralobulillar, bronquiolectasias y bronquiectasias por tracción, asociado a presencia de panal, con un gradiente ápico-basal y de predominio periférico, asimétrico, mayor a derecha. Leve a moderado enfisema paraseptal. No se observan imágenes de condensación ni nódulos sospechosos. Superficies pleurales y pericardio sin alteraciones. No se observa derrame. Corazón de tamaño normal. Dilatación del tronco de la arteria pulmonar, mide 32 mm. Restantes grandes vasos mediastínicos de trayecto y calibre normales. Linfonodos mediastínicos paratraqueales e hiliares derechos calcificados. No se observan linfonodos mayores de 10 mm. Esqueleto torácico sin lesiones traumáticas ni infiltrativas evidentes.

Impresión diagnóstica:
Enfermedad pulmonar difusa fibrosa de patrón consistente con UIP. Enfisema pulmonar moderado. Dilatación del tronco de la arteria pulmonar.